Informe de TC de tórax

Hallazgos:
Árbol traqueo-bronquial principal permeable. Atelectasia subsegmentaria basal izquierda. No se aprecian imágenes de condensación ni nódulos. Superficies pleurales y pericardio sin alteraciones. Corazón de tamaño normal. Grandes vasos mediastínicos de trayecto y calibre normales. No se observan linfonodos mediastínicos aumentados de tamaño. Esqueleto torácico sin lesiones.

Impresión diagnóstica:
Examen sin hallazgos de significado patológico.